Tomografía computada de tórax
Hallazgos: Extenso neumomediastino disecando los espacios peri vasculares y peri bronquiales, extendido a ambos espacios epi pericárdicos y a las partes blandas de la pared torácica y del cuello, no observo neumotórax. Tráquea y bronquios centrales permeables, no hay evidencias de una lesión traqueal. Moderado enfisema intersticial en ambos lóbulos superiores mayor a izquierda. Opacidad difusa de ambos campos pulmonares en “vidrio esmerilado”, más evidente en las bases. En las condiciones del estudio no identifico adenopatías mediastínicas. Corazón de tamaño normal. Las imágenes obtenidas del hemi abdomen superior no muestran alteraciones significativas.
Impresión diagnóstica: Extenso neumomediastino extendido a las partes blandas de la pared del tórax y del cuello. Signos de enfisema intersticial pulmonar. No hay evidencias de neumotórax ni desplazamiento lateral del mediastino. Alteración pulmonar difusa sugerente de infección por pneumocystis Jiroveci.